TC DE TÓRAX

HALLAZGOS:
Árbol tráqueo-bronquial principal permeable. Grandes vasos mediastínicos de trayecto y calibre normal. Insuflacion pulmonar adecuada. Los nódulos pulmonares solidos descritos en tomografía computada previa no han variado de tamaño (en control actual indicamos el promedio de los dos ejes): Nódulo de 4,5 mm en el segmento apical del lobulo superior derecho. Nódulo calcificado de 4,5 mm en el segmento apical del lobulo superior derecho. Cuatro nódulos paracisurales en el segmento anterior del lobulo superior derecho, el mayor de 6,5 mm. Nódulo de 6,5 mm en el segmento lateral del lobulo medio. Nódulo de 4 mm en el segmento medial del lóbulo medio. Nódulo de 3 mm en el segmento lingular superior. Nódulo de 2 mm en el segmento basal posterior del lóbulo inferior izquierdo. Ha aparecido un nódulo mixto (sólido y en vidrio esmerilado) de 9 mm en el segmento superior del lobulo inferior derecho. No se observa derrame pleural. No se observa linfonodos mediastínicos aumentados de tamaño. Corazón de tamaño normal.

IMPRESIÓN:
Nódulos pulmonares sólidos de naturaleza indeterminada sin variaciones. Aquellos paracisurales posiblemente corresponden a linfonodos intrapulmonares. Aparición de nódulo mixto en el segmento superior del lóbulo inferior derecho, sospechoso de lesión neoplásica.